INFORME DE TC DE TÓRAX

HALLAZGOS:
Tráquea y bronquios principales permeables. Pulmones adecuadamente insuflados, no presentan focos de condensación ni nódulos sospechosos. Atelectasia y condensación parcial en el lóbulo inferior izquierdo que se ubica se inferior y medial Aumento del derrame pleural izquierdo de contenido líquido, actualmente moderado. No se identifica linfonodos mediastínicos aumentados de tamaño. Corazón de tamaño normal. No se identifica derrame pericárdico. Grandes vasos de tamaño y trayecto normal. Ascenso gástrico en el mediastino posterior con anastomosis término-lateral a nivel de la región cervical. No se observan cambios inflamatorios o colecciones en el mediastino.. No hay evidencias de enfisema en mediastino prevertebral. Área densa adyacente a la ascenso gástrico, lateralizado a la base izquierda.

IMPRESIÓN DIAGNÓSTICA:
Derrame pleural izquierdo de mayor cuantía que en estudio anterior. Atelectasia y condensación basal izquierda.